Tomografía computada de tórax

Descripción de hallazgos:
Artefactos de movimiento. Buena opacificación de la arteria pulmonar y sus ramas. No se observan defectos de llene en el árbol arterial pulmonar compatibles con trombos. Tronco de la arteria pulmonar de 27 mm de diámetro. Cámaras cardiacas aumentadas de tamaño, con relación VD/VI < 1. Ateromatosis aortica y de arterias coronarias. Pericardio sin alteraciones. Se observa un trombo en la auricula izquierda. Grandes vasos mediastínicos sin alteraciones. No se observan linfonodos mediastínicos aumentados de tamaño. Secreciones traqueales. Resto del árbol traqueo-bronquial principal permeable. Atelectasias pasivas de ambos lobulos inferiores. Moderado derrame pleural bilateral. Esqueleto torácico sin lesiones traumáticas ni infiltrativas evidentes.

Impresión:
Examen sin evidencias de tromboembolismo pulmonar. Trombo auricular izquierdo. Cardiomegalia. Moderado derrame pleural bilateral. Atelectasias pasivas bibasales. Ateromatosis aortica y de arterias coronarias.